Tomografía computada de tórax

Hallazgos:
Examen técnicamente adecuado, con buena opacificación de la arteria pulmonar y sus ramas. No se observan defectos de lleno en el árbol arterial pulmonar compatibles con trombos. Tronco de arteria pulmonar levemente dilatado, mide 30 mm de diámetro. Corazón aumentado tamaño, a expensas de cavidades izquierdas, con relación VD/VI menor a 1. Grandes vasos mediastínicos de calibre y trayecto conservados. Escasas placas ateromatosas calcificadas en el arco aórtico y aorta abdominal. No se observan adenopatías mediastínicas. Árbol traqueo-bronquial principal permeable. Opacidades difusas en vidrio esmerilado de predominio periférico en todos los lóbulos pulmonares, con tendencia a fomar condensaciones en la periferia, especialmente los lóbulos inferiores. No se observa derrame pleural ni neumotórax. Derrame pericárdico de leve cuantía. Esqueleto torácico sin lesiones traumáticas ni destructivas.

Impresión diagnóstica:
Examen sin evidencias de tromboembolismo pulmonar. Condensaciones pulmonares y opacidades en vidrio esmerilado difusas con patrón típico de neumonía por COVID 19. Ateromatosis aórtica. Cardiomegalia. Derrame pericárdico de leve cuantía. Leve dilatación del tronco de la arteria pulmonar